Hallazgos: Arbol traqueobronquial principal permeable. En comparación con examen previo se mantiene el compromiso difuso del parénquima pulmonar, de forma bilateral y caracterizado por opacidades reticulares intralobulillares de predominio periférico asociado a bronquiectasias por tracción y áreas en vidrio esmerilado. Este compromiso no presenta variaciones significativas con respecto a examen previo, pero si se aprecia una progresión evidente con respecto a tomografías iniciales del año 2008 y 2010. No se observa derrame pleural. Grandes vasos de trayecto normal. La aorta ascendente mide 47 mm y la descendente 26 mm. El tronco de la arteria pulmonar mide 26 mm. Corazón de tamaño normal. Pericardio sin alteraciones. Linfonodos mediastínicos aumentados en número, algunos calcificados. Ateromatosis aórtica. Esqueleto torácico sin alteraciones.
Impresión diagnóstica: Enfermedad intersticial del parénquima pulmonar asociado a elementos de fibrosis Dilatación de la aorta ascendente. Ateromatosis aórtica.